HALLAZGOS:
Árbol traqueo-bronquial principal permeable. Atelectasia subsegmentaria en el segmento medial del lobulo medio ,pulmones sin imágenes de condensación. Se observa nódulo solido poligonal de 5 mm ubicado en el segmento lateral del lóbulo medio, compatible con linfonodo (imagen 75). Se observan pequeños nódulos de hasta 4 mm de diametro, en el LII (imágenes 116 y 142) y en el LID (imagen 138), todos de aspecto benigno. Superficies pleurales y pericardio sin alteraciones. Corazón de tamaño normal. Tronco de la arteria pulmonar de tamaño normal mide 25 mm de diametro. Grandes vasos mediastínicos de trayecto y calibre normales. No se observan linfonodos mediastínicos aumentados de tamaño. Esqueleto torácico sin lesiones traumáticas ni infiltrativas evidentes.

IMPRESIÓN:
Nódulos pulmonares de aspecto benigno.